Tomografía computada de tórax
Hallazgos: Examen técnicamente correcto, con adecuada opacificación del tronco pulmonar. Persiste el defecto de llene central de la arteria subsegmentaria basal posterior derecha compatible con trombo, no se identifica nuevos defectos de llene del árbol arterial pulmonar. Tronco arterial pulmonar mide 23 mm. Corazón de tamaño normal. Relación VD/VI <1. Tráquea y bronquios principales permeables. Foco de consolidación en segmento basal posterior del lóbulo inferior derecho, de menor tamaño que en estudio previo. No se observa nódulos pulmonares mayores a 4mm. No se observa neumotórax. Derrame pleural laminar derecho. No se observa linfonodos aumentados de tamaño. Esqueleto torácico sin lesiones traumáticas ni infiltrativas.
Impresión: Control de tromboembolismo subsegmentario basal posterior derecho, sin cambios significativos respecto a estudio previo, sin signos de sobrecarga de ventrículo derecho. Imagen sugerente de infarto pulmonar basal posterior derecho, de leve menor tamaño.